TC de tórax
Hallazgos: Corazón y vasos del mediastino de calibre y trayecto normal. Hipertrofia concéntrica de las paredes del ventrículo izquierdo. Calcificación del arco aórtico y arterias coronarias. Placas ateromatosas en ambas arterias subclavias. No observo adenopatías mediastínicas o hiliares. Tráquea y bronquios principales permeables. Pulmones insuflados, sin demostrar nódulos sospechosos en este estudio. Mínimo enfisema y discreta alteración intersticial inespecífica, especialmente en las bases pulmonares. No se demostró lesiones óseas destructivas.
Impresión: Sin evidencias de diseminación torácica. Ateromatosis aorto coronaria.